TC de tórax
Hallazgos: Cáncer de colon sigmoides. No se cuenta con exámenes previos. Hallazgos. Vía aérea principal permeable. Leve dilatación bronquial cilíndrica en el lóbulo medio y lóbulos inferiores. No se observa condensaciones ni nódulos. Tampoco derrame pleural. Grandes vasos mediastínicos de calibre conservado. Placas de ateroma calcificadas parietales aórticas. Troncos supraaórticos elongados. Corazón de tamaño normal. Leve derrame pericárdico. Extensas calcificaciones en arterias coronarias. Pequeña hernia hiatal por deslizamiento. No se observaron adenopatías. Linfonodos hiliares izquierdos calcificados. Sin lesiones óseas de carácter agresivo. Secuelas de fracturas costales anteriores derechas.
Impresión diagnóstica: Sin evidencia de diseminación torácica. Bronquiectasias bibasales. Ateromatosis aortocoronaria. Leve derrame pericárdico. Pequeña hernia hiatal.